Hallazgos:
Tráquea y bronquios fuentes permeables. Engrosamiento de las paredes bronquiales, de predominio hacia los lóbulos inferiores. Bronquiectasias cilíndricas centrales en los lóbulos inferiores. Amputación del bronquio para el lóbulo medio, determinando atelectasia completa de éste. Algunas densidades nodulares centrolobulillares mal definidas en los lóbulos inferiores, de predominio a izquierda en el lóbulo superior derecho. Pequeño foco de relleno alveolar periférico en el segmento apical del lóbulo superior derecho.. No se observa derrame pleural. Corazón de tamaño normal. Pericardio sin alteraciones. Grandes vasos mediastínicos de trayecto y calibre conservado. Placas de ateroma parcialmente calcificadas aórticas. Adenopatía paratraqueal inferior derecha de 11 mm. Se observa algunos linfonodos calcificados mediastínicos. Hemangioma vertebral en cuerpo T10. No se observa lesiones traumáticas ni destructivas de esqueleto óseo torácico. Pequeña hernia hiatal por deslizamiento.

Impresión:
Atelectasia del lóbulo medio, con signos de obstrucción del bronquio lobar. Pequeño foco de relleno alveolar en el lóbulo superior derecho y cambios inflamatorios bilaterales de la vía aérea pequeña. Adenopatía paratraqueal inferior derecha, inespecífica. Ateromatosis aórtica. Pequeña hernia hiatal.